Descripción de hallazgos: Artefacto de movimiento. Árbol traqueobronquial principal permeable. Pulmones poco insuflados sin imágenes de condensación. Nódulo sólido de 7 mm en el segmento basal lateral del lóbulo inferior izquierdo (imagen 193), sin cambios significativo de tamaño. Bandas atelectásicas bibasales y en língula. Superficies pleurales y pericardio sin alteraciones. Corazón de tamaño normal. Grandes vasos mediastínicos de calibre normales. La arteria pulmonar mide 24 mm. Aorta torácica elongada, con algunas placas ateromatosas hipodensas parcialmente calcificadas. Troncos supraaórticos elongados. Adenopatía retroesofágica de 12 mm, sin cambios. No se observan otros linfonodos mediastínicos aumentados de tamaño. Algunos linfonodos retrocrurales derechos de hasta 5 mm, sin cambios. Columna dorsal con cambios degenerativos, sin lesiones infiltrativas evidentes. Secuelas de fracturas del arco costal posterior de la onceava y doceava costilla izquierdas. Tiroides difusamente aumentada de tamaño.
Impresión: Nódulo pulmonar basal izquierdo, indeterminado, sin cambios. Adenopatía retroesofágica sin variación. Bocio difuso.